TOMOGRAFÍA COMPUTADA DE TÓRAX

DESCRIPCIÓN DE HALLAZGOS:
Vía aérea principal permeable. Atelectasias subsegmentarias en el segmento basal lateral del lóbulo inferior derecho y segmento anteromedial del lóbulo inferior izquierdo. Condensación pulmonar en segmentos basal medial del lóbulo inferior derecho y segmento posterior de lóbulo superior derecho. No se observan nódulos sospechosos de malignidad. Superficie pleural y pericardio sin alteraciones. Corazón de tamaño normal con calcificaciones de las arterias coronarias. Trombo de aspecto crónico periférica en el tronco venoso braquiocefálico derecho con leve disminución de calibre que se extiende a la vena cava superior proximal rodeando catéter de diálisis. Vena yugular interna derecha y subclavia de calibre conservado, permeables. Catéter venoso ingresa por la vena yugular interna izquierda con extremo distal en unión cavo atrial. El tronco venoso braquiocefálico izquierdo se observa permeable y sin signos de trombosis. Vena cava inferior permeable de calibre conservado. Dilatación del tronco de arteria pulmonar, mide 33 mm, con una relación aorta/arteria pulmonar mayor a 1. Calcificaciones parietales de los vasos supraaórticos, aórticos y aorta descendente. El resto de grandes vasos mediastínicos de calibre y trayecto conservado. No se observan adenopatías mediastínicas. Disminución generalizada de la densidad ósea, observándose en la columna dorso lumbar alternancia de áreas escleróticas con áreas más lúcidas en patrón de "camiseta de rugby".

IMPRESIÓN:
Atelectasias subsegmentarias bibasales. Focos de condensación en lóbulo superior e inferior derecho. Trombosis crónica de vena cava superior proximal y tronco venoso braquiocefálico derecho. Ateromatosis aorta coronaria. Dilatación del tronco de la arteria pulmonar. Osteodistrofia renal.